Hallazgos:
Enfisema pulmonar. Persiste condensación en el lóbulo inferior derecho de similares características que en el estudio anterior. Leve condensación basal posterior izquierda. Ha disminuido levemente el derrame pleural. No se observan otros focos de condensación. Grandes vasos y corazón sin variaciones. No se observan adenopatías mediastínicas.